Informe de TC de tórax

Hallazgos:
Árbol traqueo bronquial principal permeable. Grandes vasos mediastínicos de trayecto y calibre normal. Ya no se observan colecciones pleurales ni neumotórax que era visible en estudio anterior. El bronquio periférico comunicado previamente con la cavidad pleural se observa adherido a la superficie diafragmática. Diafragma ascendido, mal definido en situación lateral, sin evidencias de herniación de contenido abdominal al tórax. Linfonodos mediastínicos de tamaño conservado. Corazón de tamaño normal. No se visualiza derrame pericárdico.

Impresión diagnóstica:
Control de fístula broncopleural y comunicación de la cavidad pleural con la cavidad abdominal.